Descripción de hallazgos:
Artefacto de movimiento cardíaco. Hemidiafragma derecho ascendido. Adecuado contraste de la arteria pulmonar y sus ramas principales. Defectos de llene en ramas para los segmentos apical del lóbulo superior derecho, medial del lóbulo medio y basales posterior y lateral del lóbulo inferior derecho compatibles con trombos. Tronco arterial pulmonar de calibre normal. Corazón de tamaño normal. No se observa derrame pericárdico. Aorta torácica de calibre normal, permeable, con placas de ateroma parcialmente calcificadas parietales. Troncos supraaórticos elongados. No se observa adenopatías mediastínicas. Algunos linfonodos calcificados. No se observa derrame pleural. Vía aérea principal permeable. No se observa focos de condensación ni nódulos sospechosos. Esqueleto sin lesiones destructivas. Sonda enteral avanzada a estómago.

Impresión:
Tromboembolismo pulmonar segmentario derecho sin signos de sobrecarga ventricular derecha. Ateromatosis aórtica.